DESCRIPCIÓN DE HALLAZGOS:
Examen técnicamente adecuado, con buena opacificación de la arteria pulmonar y sus ramas. Se observa un defecto de llene en ramas segmentarias posterior y lateral del LID compatibles con trombos. Tronco de la arteria pulmonar de 27 mm de diámetro. Cámaras cardiacas de tamaño conservado, con relación VD/VI < 1. Árbol tráqueo-bronquial principal permeable, con tubo endotraqueal a 4cm de la carina. Grandes vasos mediastínicos de trayecto y calibre normal. Pulmones disminuidos de volumen. Patrón de densidades reticulares, asociado a bronquiectasias por tracción, y panalización que presenta gradiente apico-basal mayor que en examen previo, asociado a opacidad en vidrio esmerilado difusa. No se observa derrame pleural. Linfonodos mediastínicos aumentados de tamaño, principalmente a paratraqueal derecho y subaortico. Corazón de tamaño normal. Aorta con calcificaciones parietales. Arterias coronarias con calcificaciones. Sonda enteral con extremo en estomago.

IMPRESIÓN:
Signos de tromboembolismo pulmonar en las ramas segmentarias del LID, sin signos de sobrecarga de cavidades derechas. Enfermedad pulmonar difusa con patrón UIP con progresión respecto a examen previo, asociado a signos de posible reagudización o sobreinfección. Múltiples adenopatías mediastinicas. Ateromatosis aórtica y coronario.